Informe de TC de tórax

Antecedentes clínicos:
Aneurisma de aorta ascendente.

Hallazgos:
Dilatación de la región tubular de la aorta ascendente con diámetro máximo en este control de 47 mm, similar al estudio previo. Engrosamiento y calcificación en la válvula aórtica. Válvula aórtica bicúspide. Troncos supraaórticos permeables. El tronco de la arteria pulmonar mide 31 mm Corazón de tamaño normal. El VD es prominente. Vía aérea permeable. No se observan focos de condensación o nódulos mayores de 5 mm. No se observa derrame pleural. Linfonodos hiliares y mediastínicos de tamaño normal. Estructura ósea sin lesiones.

Impresión:
Aneurisma de aorta ascendente sin cambios y sin signos de complicación.